DESCRIPCIÓN DE HALLAZGOS: Tráquea y bronquios principales permeables. Escasas secreciones traqueales. Leve engrosamiento parietal bronquial difuso. No se observan focos de condensación ni nódulos sospechosos. Opacidades en vidrio esmerilado periféricas en ambos lóbulos superiores y en el segmento lateral del lóbulo medio, asociados a tenue retículo y engrosamiento septal. Pequeños nódulos de 2 mm calcificados localizados en el lóbulo superior izquierdo, de aspecto benigno. No se observa derrame pleural ni pericárdico. Dilatación del VD. Grandes vasos mediastínicos permeables y calibre conservado. Aorta elongada, con placas de ateroma calcificadas. No se observan linfonodos mediastínicos, hiliares ni axilares aumentados de tamaño. Hernia de Bochdalek derecha, con contenido graso, no complicada. Cambios degenerativos multisegmentarios de la columna dorsal con disminución de altura de los cuerpos vertebrales dorsales medios. Hemangioma del cuerpo vertebral de L1. Secuelas de fracturas anteriores del cuarto y quinto arcos costales bilaterales.
IMPRESIÓN: Sin evidencia de diseminación torácica. Opacidades en vidrio esmerilado en lóbulos superiores y lóbulos medio, de aspecto inflamatorio-infeccioso. Leve dilatación ventricular derecha. Ateromatosis aórtica.